Hallazgos: Árbol tráqueo-bronquial principal permeable. Pulmones bien insuflados, sin imágenes de condensación, atelectasias lineales en segmento lingular inferior. Se observan nódulos de 2.6 mm en segmento lateral de lóbulo medio, 3 mm en segmento superior de LID y dos de 2.5 mm en segmento superior de LII. No se observa derrame pleural. Grandes vasos mediastínicos de trayecto y calibre normal. Tronco de arteria pulmonar mide 24 mm. Algunas placas ateromatosas cálcicas aorticas. Vasos de mediastino superior elongados y arteria carótida común izquierda desemboca en un tronco común con tronco arterial braquiocefàlico en arco aortico, lo que corresponde a variante anatómica. Corazón de tamaño normal. No se observa linfonodos mediastínicos aumentados de tamaño.
Impresión: Pequeños nódulos pulmonares de origen indeterminado.